INFORME DE TC DE TÓRAX

HALLAZGOS:
Tráquea y bronquios principales permeables. Estructuras vasculares mediastínicas de trayecto y calibre normales. No se observa linfonodos mediastínicos aumentados de tamaño. Corazón de tamaño normal. Pericardio fino. Pequeño nódulo de 2 mm en el segmento posterior del lóbulo superior derecho. No se observa derrame pleural. Diminución difusa de los coeficientes de atenuación del hígado compatible con esteatosis.

IMPRESIÓN:
Pequeño nódulo de naturaleza indeterminada en el lóbulo superior derecho. Esteatosis hepática.